Informe de TC de tórax
Hallazgos: Árbol traqueo-bronquial principal permeable. No se observa focos de condensación ni nódulos sospechosos. Opacidades subpleurales bibasales que desaparecen prácticamente de forma completa con el decúbito solamente persistendo algunas bandas, de aspecto atelectásico. Superficies pleurales y pericárdica sin alteraciones. Corazón de tamaño normal. Grandes vasos mediastínicos de calibre conservado. El tronco de la arteria pulmonar mide 26 mm. Placa de ateroma calcificada en el tronco arterioso braquiocefálico. No se observan adenopatías mediastínicas. Mínimos cambios degenerativos dorsales. No se observan lesiones óseas destructivas en el esqueleto torácico.
Impresión: Ateromatosis de troncos vasculares supraaórticos. Estudio sin signos de enfermedad intersticial.